Hallazgos:
Examen técnicamente adecuado, con buena opacificación de la arteria pulmonar y sus ramas. No se observan defectos de llene en el árbol arterial pulmonar compatibles con trombos. Tronco de la arteria pulmonar de 24 mm de diámetro. Cámaras cardiacas de tamaño conservado, con relación VD/VI < 1. Grandes vasos mediastínicos de calibre trayecto normal. No se observan linfonodos mediastínicos aumentados de tamaño. Superficies pleurales. Pericardio fino. Árbol traqueo-bronquial principal permeable. Pulmones adecuadamente insuflados, sin imágenes de condensación ni nódulos pulmonares mayores 5 mm de diámetro. Atelectasias lineales en ambas bases pulmonares. Esqueleto torácico sin lesiones traumáticas ni destructivas. Los segmentos visible del abdomen destaca pequeña lesión hepática de aspecto quístico de 8 mm de diámetro en el segmento VIII.

Impresión diagnóstica:
Examen sin evidencias de tromboembolismo pulmonar.